TC DE TÓRAX

DESCRIPCIÓN DE HALLAZGOS:
Tráquea y bronquios centrales permeables. Enfisema pulmonar de carácter leve y predominio a lóbulos superiores. No se observa nódulos sospechosos. Banda atelectásica lingular inferior. En el mediastino no demostró adenopatías, el corazón y los vasos son de calibre y trayecto normal. Corazón de tamaño normal.

IMPRESIÓN:
Sin evidencias de diseminación torácica de primario conocido.